Hallazgos:
Los pequeños nódulos pulmonares bilaterales visibles en examen previo no han aumentado de tamaño (todos menores de 4 mm de diámetro y algunos calcificados). No se han agregado nuevos nódulos pulmonares. No se observa derrame pleural. Arbol traqueo bronquial principal permeable. Estructuras vasculares mediastínicas sin alteraciones. No se observa linfonodos mediastínicos aumentados de tamaño. Cámaras cardiacas de tamaño normal.

Impresión:
Control de nódulos pulmonares estables en tamaño en más de un año.